Hallazgos: Árbol traqueo-bronquial principal permeable. Enfisema de predominio centrolobulillar y de predominio apical. Pulmones adecuadamente insuflados, sin imágenes de condensación ni nódulos sospechosos. Superficies pleurales y pericardio sin alteraciones. Corazón de tamaño normal. Placas calcificadas coronarias. Dilatación de la aorta ascendente, mide hasta 45 mm, con compromiso de la raiz aórtica. En el arco aórtico es de calibre normal. Hacia distal, se identifica dilatación aneurismática fusiforme de hasta 37 mm a nivel de T11. Placas aorticas calcificadas. Grandes vasos mediastínicos de trayecto y calibre normales. No se observan linfonodos mediastínicos aumentados de tamaño. Esqueleto torácico sin lesiones traumáticas ni infiltrativas evidentes. Cambios degenerativos en los cuerpos vertebrales de la columna vertebral.
Impresión: Sin hallazgos sugerentes de diseminación en el tórax. Enfisema pulmonar. Aterosclerosis aórtica y coronaria. Dilatación aneurismática de aorta ascendente y descendente.